Tomografía computada de tórax

Hallazgos:
Se logra adecuado contraste a nivel de arteria pulmonar y ramas segmentarias. Defecto de llene en bifurcación para los segmentos basal posterior y basal lateral del LID. Arteria pulmonar a nivel de la bifurcación de calibre normal. Mide 24 mm. Cámaras cardiacas de tamaño normal, con relación VD/VI igual a 1. Trayecto fistuloso desde remanente esofágico hasta bolsa recolectora en región subcutánea anterior. Árbol tráqueo-bronquial principal permeable. Moderado derrame pleural bilateral con atelectasia pasiva en los lóbulos inferiores. Nódulo sólido de 4 mm en segmento superior del LII. No se observa linfonodos mediastínicos, hiliares ni parietales aumentados de tamaño. No se observa derrame pericárdico. Estructura ósea sin hallazgos significativos.

Impresión:
Signos de TEP segmentario basal derecho. Moderado derrame pleural bilateral, con atelectasia pasiva de segmentos basales posteriores. Nódulo pulmonar izquierdo de naturaleza indeterminada.